TC de tórax

Descripción de hallazgos:
Traquea y bronquios principales permeables, con tubo endotraqueal previo a carina. Lumen esofágico ocupado por sonda naso enteral, con extremo distal en estomago. Vía venosa central ingresando por sub clavia derecha, con extremo en vena cava superior. Atelectasia de lóbulo inferior izquierdo, banda atelectásica en lóbulo medio y atelectasias basales derechas asociadas a leve derrame pleural bilateral. Múltiples adenopatías mediastínicas de hasta 3.5 cms. pre traqueales e infra carinales, asociadas a engrosamiento del hilio pulmonar derecho, de bordes espiculados en región adyacente al parénquima pulmonar, de difícil delimitación en este estudio sin contraste. Nódulo pulmonar de 10 mms. de bordes bien definidos, adyacente a bronquio para segmento apical del lóbulo superior derecho. Leve derrame pleural bilateral. Corazón de tamaño conservado. No se observa derrame pericardico. Aorta y arteria pulmonar de calibre normal.

Impresión:
Engrosamiento de hilio pulmonar derecho, asociado a múltiples adenopatías mediastínicas, las que pueden ser de origen neoplásico. Nódulo pulmonar derecho de naturaleza indeterminada. Atelectasia del lóbulo inferior izquierdo y bandas atelectásicas basales derechas y en lóbulo medio. Leve derrame pleural bilateral.